Informe de TC de tórax
Hallazgos: Se logra adecuado contraste a nivel de arteria pulmonar y ramas segmentarias. Arteria pulmonar a nivel de la bifurcación alcanza los 35 mm. Persiste gran defecto central de llene de la arteria pulmonar izquierda con repermeabilización parcial de ramas del segmento basal posterior y anterior del lóbulo inferior izquierdo, y del segmento lingular superior. Persiste, aunque de menor magnitud, el trombo en la arteria interlobar derecha, con repermeabilización parcial de los segmentos basales derechos y del segmento apical del lóbulo superior derecho. Persiste de similares características trombos del lóbulo medio y del segmento superior del lóbulo inferior derecho. Cámaras cardiacas de tamaño normal, sin desviación de septo y con relación VD/VI menor a 1. No se visualiza derrame pericárdico. Grandes vasos mediastínicos de trayecto normal. Árbol tráqueo-bronquial principal permeable. Pulmones regularmente insuflados, con condensaciones subsegmentarias bibasales. No se observa derrame pleural. No se observa linfonodos mediastínicos aumentados de tamaño. Catéter de quimioterapia con su extremo distal a nivel de vena cava superior.
Impresión diagnóstica: Persisten signos de tromboembolismo pulmonar bilateral con evidencias de hipertensión pulmonar, sin sobrecarga ventricular derecha, y con repermeabiliazación parcial según lo descrito. Condensaciones subsegmentarias bibasales.